Hallazgos:
Prótesis valvular aórtica, con un volumen de apertura de 2,8 cm2. Dilatación de aorta ascendente. Restantes segmentos son de calibre normal. Ateromatosis parcialmente calcificada de arco aórtico, aorta torácica y abdominal, con extensión a arteria subclavia izquierda, con placas hipodensas irregulares, especialmente en aorta descendente y abdominal, sin determinar estenosis significativas y sin cambios significativos respecto a estudio previo. Medidas de la aorta: Segmento Medida (mm) Válvula protésica (volumen de apertura) 2,8 cm2 Porción sinusal 37 x 34 x 40 Unión sino-tubular 37 x 31 Aorta ascendente proximal 47 x 44 Aorta ascendente distal 40 x 40 Arco aórtico transverso 30 x 29 Arco aórtico distal 29 x 27 Istmo 30 x 27 Aorta descendente 32 x 31 Aorta infradiafragmática 27 x 28 Aorta a la altura del tronco celíaco 21 x 25 Aorta a la altura de la arteria mesentérica superior 24 x 26 Aorta a la altura de las arterias renales 21 x 22 Aorta infrarrenal 24 x 24 Tronco de la arteria pulmonar de calibre normal, mide 27 mm de diámetro. Corazón de tamaño normal. Linfonodos mediastínicos de tamaño normal. Superficies pleurales y pericardio sin alteraciones. No se observa derrame. Árbol traqueo-bronquial principal permeable. Imágenes lineales en segmento apical del LSD asociadas a bronquiolectasias focales, de aspecto cicatricial, sin cambios. No se observa condensación. Los tres nódulos descritos previamente en el lóbulo superior derecho, de hasta 5 mm, se encuentran estables en tamaño. Nódulo poligonal paracisural izquierdo de 4 mm, con el aspecto de linfonodo intrapulmonar. Persiste masa de partes blandas de densidad heterogénea paravertebral derecha, adyacente a los cuerpos vertebrales T6-T7, estable en tamaño. Alambres de esternotomía continuos. Clips quirúrgicos mediastínicos.

Impresión:
Dilatación de aorta ascendente. Ateromatosis de la aorta, con placas de aspecto vulnerable en aorta descendente. Nódulos pulmonares derechos, de naturaleza indeterminada, estables.